Descripción de hallazgos: Árbol tráqueo-bronquial principal permeable. Tubo traqueal a 20 mm de la carina. La condensación atelectasica de ambos lóbulos inferiores persiste, se han agregado múltiples focos de condensación con broncograma aéreo, bilaterales, el de mayor tamaño en el LM. Derrame pleural bilateral, sin evidencia de tabiques ni realce pleural, respecto a estudio previo ha aumentado, especialmente a izquierda. 2 nódulos del tejido adiposo epipericárdico que miden 6 y 9 mm. Grandes vasos mediastínicos de trayecto y calibre normal. Placas de ateroma aórticas con algunas calcificaciones. Corazón de tamaño normal, sin evidencia de derrame pericárdico. Calcificaciones en arterias coronarias. Calcificaciones perihiliares izquierdas. Nódulo del lóbulo tiroideo derecho de 11 mm. Catéter venoso subclavio con extremo distal en la cava superior. Sonda enteral por esófago con extremo en el fondo gástrico.
Impresión: Han aparecido múltiples focos de condensaciones, el de mayor tamaño en lóbulo medio. Extenso derrame pleural bilateral, en aumento. Condensación y atelectasia global de ambos lóbulos inferiores sin cambios significativos. Resto sin variación.